TOMOGRAFÍA COMPUTADA DE TÓRAX

HALLAZGOS:
Artefacto de movimiento respiratorio, mayor en bases. En estas condiciones: Árbol traqueo-bronquial principal permeable. Secreciones traqueales. Tubo endotraqueal a 20 mm de la carina. No se observa focos de condensación. Nódulo sólido de bordes irregulares, de 11 mm, en la língula, sin cambios. Derrame pleural moderado bilateral, mayor a derecha, asociado a atelectasias casi completa de los lóbulos inferiores, sin cambios significativos. Corazón levemente aumentado de tamaño. Pericardio sin alteraciones. Grandes vasos mediastínicos de permeables, de calibre normal. Aorta elongada, de trayecto tortuoso y con placas de ateroma calcificadas en arco y porción descendente. Calcificaciones de arterias coronarias. No se observa linfonodos mediastínicos aumentados de tamaño. Secuelas de fracturas costales posteriores izquierdas. No se observa lesiones óseas destructivas. Sonda de alimentación avanzada a abdomen. Se han retirado los catéteres venosos centrales. Catéter epicutáneo derecho, con un loop en su extremo distal en la vena subclavia derecha. Esta última presenta una saliente de perfil de aproximadamente 9 x 9 mm, que se llena con el medio de contraste.

IMPRESIÓN DIAGNÓSTICA:
Derrame pleural bilateral moderado, asociado a atelectasias de lóbulos inferiores, de similar cuantía respecto a estudio previo. Pequeño seudoaneurisma de vena subclavia derecha, según lo descrito. Resto del estudio sin cambios significativos.